Descripción de hallazgos:
Cámaras cardiacas de tamaño conservado, con aumento de grosor de las paredes del VI. El origen de las arterias coronarias está permeable. Prótesis valvular aortica. Calcificaciones en las paredes aorticas. Aorta ascendente aumentada de calibre (41 mm). Prótesis endovascular aortica descendente, desde la aorta descendente proximal. El trombo periprotésico no presenta cambios, no hay signos de endoleak. Aumento de tamaño del aneurisma de la aorta descendente en la región supradiafragmática, mide aproximadamente 65 x 59 mm (previo 48 x 39 mm) con dilatación en su porción distal de aproximadamente 7 cm, asociado a calcificaciones de la íntima. Un segundo aneurisma de la aorta descendente a nivel retrocrural derecho y a la altura del origen de la arteria mesentérica superior ha aumentado de tamaño, mide 43 x 58 mm y medía 30 x 45 mm. Orígenes de troncos supraaórticos, tronco celíaco, arteria mesentérica superior y arterias renales permeables. Tronco de la arteria pulmonar de 29 mm de diámetro. No se observa defectos de llene en el árbol arterial pulmonar compatibles con trombos. Árbol traqueo-bronquial principal permeable. Leve engrosamiento bronquial principalmente en lóbulo inferior izquierdo. Atelectasia parcial del segmento basal posterior del lóbulo inferior izquierdo y atelectasias subsegmentarias lóbulo medio, língula y bibasales. No se observa nódulos sospechosos. Superficie pleural y pericardio sin alteraciones. No se observa linfonodos mediastínicos mayor de 10 mm. Esqueleto torácico sin lesiones traumáticas ni infiltrativas evidentes. Sutura de esternotomía continuas. Electrodos epicárdicos. Pequeñas calcificaciones en el lumen vesicular. Quistes renales bilaterales.

Impresión diagnóstica:
Aneurismas (2) de la aorta descendente torácica distal, de significativo mayor tamaño que en examen previo. Endoprótesis de aorta descendente sin signos de complicación actual. Ateromatosis cálcica aortica. Atelectasia basal izquierda. Resto del estudio sin cambios significativos.